DESCRIPCIÓN DE HALLAZGOS: Se logra adecuado contraste a nivel de arteria pulmonar y ramas segmentarias. Defectos de llene netos que ocluyen parcialmente la rama izquierda, adosada a su pared posterior, de menor tamaño que en estudio previo, y se extiende ocluyendo completamente la rama para el lóbulo inferior izquierdo y el origen de la rama para el segmento posterior del LSI. A derecha hay un defecto neto lineal que ocluye parcialmente la arteria interlobar, la rama para el lóbulo inferior y superior y ocluye completamente la rama para el lóbulo medio. Arteria pulmonar a nivel de la bifurcación de calibre aumentado, mide 31 mm. Resto grandes vasos mediastínicos de trayecto y calibre normal. Hipertrofia de arteria bronquial izquierda. Corazón de tamaño normal, con rectificación del septo interventricular, con relación VD/VI mayor a 1. Leve derrame pericárdico. Árbol tráqueo-bronquial principal permeable. Pulmones bien insuflados, con patrón de atenuación en mosaico, menos marcado que en estudio previo. Pequeña opacidad de base pleural en segmento basal lateral del LII compatible con infarto pulmonar. Banda atelectásica en lóbulo medio. No se observa derrame pleural. No se observan linfonodos mediastínicos aumentados de tamaño. En imágenes de abdomen superior se observa colelitiasis.
IMPRESIÓN: Compatible con hipertensión pulmonar tromboembolica, con persistencia de los defectos centrales bilaterales respecto a estudio previo, y alteración en el parénquima pulmonar secundario a cambios vasculares, el defecto de mayor tamaño se inicia en la rama principal izquierda y ocluye por completo rama lobar LII. Signos de hipertensión pulmonar y sobrecarga del ventrículo derecho. Colelitiasis.